Informe de TC de tórax

Hallazgos:
Arbol tráqueo bronquial principal permeable, de paredes engrosadas. Extenso enfisema centro-lobulillar, paraseptal y panacinar de predominio en lóbulos superiores y segmento superior de los lóbulos inferiores. No se observa imágenes de condensación ni nódulos sospechosos. Superficies pleurales y pericardio sin alteraciones. No se observa derrame pleural. Aorta y arteria pulmonar de calibre normal. Placas parietales calcificadas aórticas. Arterias bronquiales de calibre normal. Corazón de tamaño normal. Linfonodos hiliares y mediastínicos de tamaño normal. En situación paraaórtica izquierda se observa una lesión de morfología irregular, algo triangular, de 15 mm de diámetro, con densidad partes blandas, de contornos bien delimitados. No presenta calcificaciones. Contacta con la pared de la arteria pulmonar sin imágenes de invasión. Esqueleto torácico sin lesiones traumáticas ni infiltrativas. Vía biliar extrahepática de calibre aumentado.

Impresión:
Extenso enfisema pulmonar bilateral. Ateromatosis cálcica aórtica. Lesión nodular del mediastino anterior que puede depender remanente del timo. Se sugiere controlar.